INFORME DE TC DE TÓRAX

DESCRIPCIÓN DE HALLAZGOS:
En el territorio vascular pulmonar, todos los vasos presentan calibre normal, sin defectos de llene que sugieran tromboembolismo. El tronco de la arteria pulmonar es de calibre normal y la relación ventrículo derecho - ventrículo izquierdo es menor de 1. Ateromatosis aórtica y de las arterias coronarias. No se observan focos de condensación ni derrame pleural. Extensa enfermedad ósea metastásica.

IMPRESIÓN:
Examen negativo para tromboembolismo pulmonar.